TC de tórax
Descripción de hallazgos: Vía aérea principal permeable. No se observa focos de condensación. Opacidades en vidrio esmerilado y reticulares pulmonares bilaterales periféricas con predominio basal, asociadas a algunas líneas septales. No se observa panal. No se observa nódulos pulmonares de morfología sospechosa. Pequeños nódulos pulmonares calcificado bilaterales, benignos. Leve derrame pleural derecho y laminar izquierdo. Hernia diafragmática posterior izquierda con contenido adiposo. Grandes vasos mediastínicos permeables de calibre normal. Corazón de tamaño normal. Calcificaciones coronarias. Discreta cantidad líquido pericárdico. Algunos linfonodos mediastínicos superiores menores de 10 mm. Compromiso osteoblástico difuso del esqueleto torácico, sin fracturas, con pequeño componente de partes blandas en algunos arcos costales izquierdos. Cambios postquirúrgicos en relación los elementos posteriores de T10, con una aumento de volumen y densidad las partes blandas pre paravertebrales y algunas burbujas de gas.
Impresión: Derrame pleural bilateral. Compromiso osteoblástico difuso concordante con diseminación primario conocido. Signos de enfermedad pulmonar intersticial, con patrón indeterminado. Ateromatosis coronaria.